Descripción de hallazgos: Árbol traqueo-bronquial principal permeable. Se aprecia pequeño nódulo pulmonar calcificado en el segmento basal antero-medial del lóbulo inferior izquierdo, compatible con granuloma. Banda atelectásica en el segmento medial del lóbulo medio. No se identifican imágenes de condensación, derrame pleural ni neumotórax. Pequeña retracción pleural de aspecto cicatricial posterior del lóbulo inferior derecho. Corazón de tamaño normal. Pericardio sin alteraciones. Grandes vasos mediastínicos de trayecto y calibre normales. No se observan linfonodos mediastínicos aumentados de tamaño. Esqueleto torácico sin lesiones traumáticas ni infiltrativas evidentes.
Impresión: Sin evidencia de diseminación torácica..